Tomografía computada de tórax

Descripción de hallazgos:
Árbol tráqueo-bronquial principal permeable. Grandes vasos mediastínicos de trayecto y calibre normal. Tronco de arteria pulmonar de calibre normal, mide 24 mm. Múltiples focos de condensación bilaterales, algunos con broncograma aéreo, asociados a algunas opacidades en vidrio esmerilado e imágenes en árbol en brote, de predominio en lóbulos superiores. Numerosos nódulos sólidos bilaterales, el mayor de hasta 9 mm en el segmento anterior del LSD. No se observa derrame pleural. Adenopatías pretraqueales, hiliares aumentadas de tamaño, algunas calcificadas. Corazón de tamaño normal. Pericardio normal.

Impresión diagnóstica:
Focos de condensación bilaterales, asociados a opacidades en vidrio esmerilado, de aspecto infeccioso. Sus características no son típicas de una TBC Nódulos sólidos bilaterales, de naturaleza indeterminada. Adenopatías mediastínicas, algunas calcificadas. Se sugiere controlar.